TC de tórax
Descripción de hallazgos: Vía aérea principal permeable. Nódulos pulmonares periféricos y peribroncovasculares en el segmento apicoposterior del lóbulo superior izquierdo, lóbulo inferior izquierdo y, en menor medida en el pulmón derecho, de márgenes parcialmente definidos, no cavitados, acompañados de opacidades parcheadas en vidrio esmerilado. Engrosamiento septal liso y del intersticio axial pulmonar bilateral. Derrame pleural bilateral moderado sin signos de loculación. Catéter central derecho yugular con extremo distal en vena cava superior. Grandes vasos mediastínicos de calibre normal. Calcificaciones parietales aórticas. Corazón de tamaño normal, no se observa derrame pericárdico. Linfonodos mediastínicos paratraqueales inferiores bilaterales de hasta 12 mm. Sin lesiones óseas de carácter agresivo. Contenido denso en el lumen vesicular, puede corresponder a barro biliar o a colelitiasis.
Impresión diagnóstica: Nódulos pulmonares y vidrio esmerilado bilateral, de predominio izquierdo, pudieran ser de origen infeccioso. Moderado derrame pleural bilateral. Signos de edema pulmonar. Adenopatías mediastínicas. Ateromatosis aórtica.